Informe de TC de tórax

Hallazgos:
Árbol tráqueo-bronquial principal permeable. Grandes vasos mediastínicos de trayecto y calibre normal. Aorta ascendente de 32 mm de diámetro. Aorta descendente de 28 mm de diámetro. Tronco arteria pulmonar de 22 de diámetro. Pulmones bien insuflados, sin imágenes de condensación. Dos pequeñas imágenes quísticas enfisematosas a derecha. Banda lineal de aspecto residual en língula. No se observa derrame pleural. No se observan linfonodos mediastínicos aumentados de tamaño. Corazón de tamaño normal.

Impresión:
Examen sin hallazgos significativos.